Informe de TC de tórax
Descripción de hallazgos: Árbol traqueo-bronquial principal permeable, con leve engrosamiento de las paredes bronquiales y algunas imágenes de impactación mucosa en la periferia. Bronquiectasias cilíndricas en el segmento anterior del lóbulo superior derecho. Pequeños nódulos centrolobulillares mal definidos en el segmento posterior del LSD. Tenue patrón de atenuación en mosaico bilateral. Atelectasia subsegmentarias en lóbulo medio y língula. Nódulos pulmonares sólidos bilaterales, de distribución al azar: - De 6 mm ubicado en el segmento superior del LID (imagen 154); - de 4 mm en los segmentos basal lateral del LID y basal posterior del LII (imágenes 205 y 217), anterior del LSI (imagen 75) y superior del LII (imagen 170); - y de 3 mm en los segmentos apicoposterior del LSI (imagen 62), basal lateral del LID (imagen 243) y en segmentos basal lateral y posterior del LII (imágenes 219 y 250). Otros dos nódulos de 6 mm en el segmento anterior del LSD y LM, con aspecto de linfonodos intrapulmonares. Superficies pleurales y pericardio sin alteraciones. Corazón de tamaño normal. Grandes vasos mediastínicos de trayecto y calibre normales. No se observa linfonodos mediastínicos aumentados de tamaño. Esqueleto torácico sin lesiones destructivas ni infiltrativas evidentes. Tiroides de tamaño normal, con algunos pequeños nódulos hipodensos en el lóbulo izquierdo.
Impresión: Nódulos pulmonares bilaterales, que por su distribución y número pueden corresponder a implantes secundarios. Enfermedad de la via aérea caracterizada por bronquiectasias cilíndricas, engrosamiento parietal, impactación mucosa bronquial y patron en mosaico. Nódulos tiroideos.